Informe de TC de tórax

Hallazgos:
Tráquea y bronquios principales permeables. No se observa focos de consolidación pulmonar. Nódulos pulmonares bilaterales de 6 mm en segmento basal lateral del lóbulo inferior izquierdo (Imagen 251) y de 5 mm en segmento basal lateral del lóbulo inferior derecho (imagen 183). Pequeños nódulos calcificados en el segmento basal posterior del lóbulo inferior izquierdo, benignos. Leve enfisema centrolobulillar y paraseptal, mayor en lóbulos superiores. Tenues opacidades en vidrio esmerilado pulmonares periféricas, mayores en los lóbulos superiores, posiblemente en relación con hábito tabáquico. Corazón de tamaño normal. Grandes vasos mediastínicos de grosor y trayecto normales. No se observa adenopatías mediastínicas. Calcificación de 10 mm en tejido adiposo paracardíaco izquierdo, inespecífica. Cambios degenerativos en columna dorsal. Esqueleto sin lesiones infiltrativas

Impresión diagnóstica:
Pequeños nódulos pulmonares bilaterales, inespecíficos. Enfisema pulmonar.